HALLAZGOS: Tráquea y bronquios principales permeables. Numerosos nódulos pulmonares bilaterales, los mayores ubicados en segmento basal lateral y posterior del lóbulo inferior derecho, midiendo 6 mm y 10 mm respectivamente. Corazón de tamaño normal. Leve derrame pericárdico. Superficies pleurales sin alteraciones. Grandes vasos mediastínicos de calibre y trayecto conservado. La aorta ascendente mide 35 mm y la descendente 27 mm. Leve cantidad de placas ateromatosas calcificadas en el arco aórtico. El tronco de la arteria pulmonar mide 24 mm. No se observa linfonodos mediastínicos aumentados de tamaño. Linfonodos hiliares bilaterales, miden 13 mm a izquierda y 8 mm a derecha. Sonda enteral intraesofáfica avanzada hacia intestino. Esqueleto torácico sin alteraciones.
IMPRESIÓN: Numerosos nódulos pulmonares, sugerentes de implantes secundarios en contexto de enfermedad de base. Adenopatías hiliares bilaterales. Ateromatosis aórtica.